Tomografía computada de tórax

Hallazgos:
Árbol tráqueo-bronquial principal permeable. Grandes vasos mediastínicos de trayecto y calibre normal. Aorta y vasos supraaoticos con placas ateromatosas calcificadas. Pulmones bien insuflados. Leve derrame pleural bilateral con atelectasias adyacentes en ambos lóbulos inferiores, pequeñas calcificaciones puntiformes en estas mismas localizaciones. Pequeños focos de relleno alveolar bibasales. Algunos nódulos pulmonares calcificados bilaterales menores de 4 mm. No se observa linfonodos mediastínicos aumentados de tamaño. Corazón de tamaño normal. Tubo endotraqueal cercano a la carina. Sonda transesofagica avanzada hasta estomago. Extensos cambios degenerativos de columna dorsal. Calcificación de cartílagos costales.

Impresión:
Pequeños focos de relleno alveolar bilaterales. Derrame pleural bilateral con atelectasias adyacentes. Ateromatosis aórtica.